TC de tórax
Descripción de hallazgos: Se dispone de tomografía computada de septiembre del 2012 para comparar. Vía aérea a nivel de la tráquea y bronquios principales permeables. Signos de lobectomía inferior derecha. Leve engrosamiento pleural derecho y bandas parenquimatosas cicatriciales. Pequeño traqueocele derecho. No identifico nódulos ni focos de condensación. Persiste el quiste pulmonar subpleural en relación al segmento posterior del lóbulo superior derecho, actualmente mide 23 mm. No identifico signos de derrame pleural ni neumotórax. Corazón de tamaño conservado. No se observan linfonodos mediastínicos mayores de 10 mm. Pequeña hernia hiatal. Esqueleto torácico de aspecto conservado.
Impresión diagnóstica: Lobectomía inferior derecha. Atelectasia del aspecto cicatricial en el segmento posterior del lóbulo superior derecho, sin cambios respecto a examen previo.